INFORME DE TC DE TÓRAX
HALLAZGOS: Tráquea y bronquios principales permeables. No se identifica focos de condensación ni nódulos sospechosos. Pequeños nódulos calcificados pulmonares bilaterales, benignos. Tampoco hay presencia de derrame pleural ni pericárdico. Grandes vasos mediastínicos de calibre y trayecto conservado. No se observan adenopatías hiliares, mediastínicas ni axilares. Algunos linfonodos mediastínicos e hiliares calcificados. Corazón de tamaño normal. Cambios degenerativos esternoclaviculares bilaterales. Moderada discopatía degenerativa dorso - Lumbar. Incurvación escoliótica en columna dorsal en S itálica. Costilla cervical bilateral, como variante anatómica. Línea pequeñas calcificaciones mamarias derechas.
IMPRESIÓN: Examen sin evidencias de diseminación intratorácica.